Informe de TC de tórax
Descripción de hallazgos: Árbol tráqueo-bronquial principal permeable. Condensación y atelectasia del lóbulo superior y segmento apical del lóbulo inferior a derecha, de similar extensión que en examen previo, con área de menor densidad en su interior sugerente de necrosis. El nódulo pulmonar del lóbulo superior izquierdo ha aumentado de tamaño, mide actualmente 37 mm de diámetro mayor y presenta área necrótica en su interior. Enfisema paraseptal y centrolobulillar sin cambios significativos. No se observa derrame pleural ni neumotórax. Grandes vasos mediastínicos de trayecto y calibre normal, con alguna placas parietales aórticas. Engrosamiento parietal concéntrico de las carótidas sin cambios significativos. Linfonodo subcarinal de 8 mm en el eje menor, sin cambios. Corazón de tamaño normal con leve derrame pericárdico sin cambios. Reservorio de quimioterapia en pared torácica anterior izquierda, con extremo distal del catéter en vena cava superior, en relación al cual persiste el defecto de llene sugerente de trombo anteriormente descrito. Disminución de calibre de la vena cava superior a nivel de su desembocadura en la aurícula derecha, sin cambios que consignar. Esclerosis de la superficie interna desde la segunda a sexta costillas en relación a la condensación descrita a derecha. Aumento focal de atenuación de los tejidos blandos en la pared dorsal superior derecha adyacentes sin cambios con respecto a examenes previos.
Impresión: Control de Ca pulmonar etapa IV. Condensación y atelectasia pulmonar derecho sin cambios significativos. Masa pulmonar izquierda con área de aspecto necrótico, de mayor tamaño que en exámenes previos. Trombosis parcial de la vana cava superior.